INFORME DE TC DE TÓRAX
HALLAZGOS: Vía aérea principal permeable. Focos de vidrio esmerilado y condensación bilaterales, algunos de morfología redondeada, que comprometen todos los lóbulos pulmonares, de distribución predominantemente periférica y, en menor medida, peribroncovascular. Atelectasias subsegmentarias bibasales. No se observa derrame pleural. Corazón de tamaño normal. Leve derrame pericárdico. Grandes vasos mediastínicos de calibre normal. Ateromatosis aórtica. No se identifican linfonodos mayores de 10 mm. No se aprecian lesiones óseas de carácter agresivo. Osificación del ligamento longitudinal anterior en los niveles dorsales inferiores, sugerente de DISH. Esteatosis hepática. Colecistolitiasis. Hernia hiatal. Divertículos colónicos, sin signos de complicación.
IMPRESIÓN DIAGNÓSTICA: Neumonía multifocal, con patrón altamente sugerente de COVID-19. Leve derrame pericárdico. Ateromatosis aórtica. Esteatosis hepática. Colecistolitiasis. Hernia hiatal. Divertículos colónicos no complicados.